Informe de TC de tórax

Hallazgos:
Árbol traqueo-bronquial principal permeable. Enfisema paraseptal substancial con bulas de hasta 64 mm, y moderado centroacinar. No se observa focos de condensación. Nódulo de 3 mm en el segmento posterior del LSD (imagen 139). Tenues opacidades en vidrio esmerilado en aspecto posterior de lóbulos inferiores, de aspecto hipoventilatorio. Superficies pleurales y pericardio sin alteraciones. Corazón de tamaño normal. Grandes vasos mediastínicos de trayecto y calibre normales. Adenopatía periesofágica inferior de 10 mm. Nódulos tiroideos derechos hipodensos de hasta 7 mm. Esqueleto torácico sin lesiones de aspecto agresivo.

Impresión:
Enfisema pulmonar severo. Pequeña adenopatía periesofágica. Pequeño nódulo pulmonar derecho, indeterminado. Nódulos tiroideos derechos.